Tomografía computada de tórax
Hallazgos: Vía aérea principal permeable. No se observa focos de condensación. Persiste nódulo pulmonar en el segmento anterior de lóbulo superior derecho (imagen 73) de 7 mm, sin variaciones respecto a examen previo. Opacidad nodular de 5 mm en el segmento anterior de lóbulo superior izquierdo (imagen 55), también sin cambios. No han aparecido nuevos nódulos. No se observa derrame pleural. Grandes vasos mediastínicos permeables y de calibre normal. Corazón de tamaño normal. Linfonodos mediastínicos de tamaño normal. Esqueleto torácico sin lesiones destructivas.
Impresión: Sin variaciones respecto a examen previo.